Hallazgos: Vía aérea principal permeable. Opacidades en vidrio esmerilado peribroncovasculares en los lóbulos superiores e inferior izquierdo, y pequeños focos de condensación en los segmentos basales del lóbulo inferior izquierdo. Moderado derrame pleural bilateral de predominio derecho, no loculado. Corazón con dilatación biauricular y del ventrículo izquierdo. Hiporrealce y adelgazamiento miocárdico apical compatible con infarto no reciente. Defecto de llene en orejuela aurícula izquierda de 13 mm. Moderado derrame pericárdico. Stent en arteria circunfleja. Tronco de la arteria pulmonar de 30 mm. Restantes grandes vasos mediastínicos de calibre normal, permeables. Adenopatías mediastínicas e hiliar izquierda de hasta 11 mm. No se identifican lesiones óseas de aspecto agresivo.
Impresión: Ocupación bilateral del espacio aéreo, puede tener origen infeccioso. Moderado derrame pleural bilateral no loculado y moderado derrame pericárdico. Defecto de llene en aurícula izquierda sugerente de trombo intracavitario. Cardiomegalia asociada a infarto apical de aspecto no reciente. Leve dilatación del tronco de la arteria pulmonar. Adenopatías mediastínicas e hiliar izquierda.